DESCRIPCIÓN DE HALLAZGOS:
Leve artefacto por movimiento cardíaco. Adecuado contraste de la arteria pulmonar y sus ramas. No se observa defectos de llene sugerentes de trombos. Tronco arterial pulmonar de calibre normal. Corazón aumentado tamaño por crecimiento de la aurícula izquierda. Adecuada relación entre los ventrículos. No se identifica derrame pericárdico. Aorta torácica de calibre conservado, con placas de ateroma parcialmente calcificadas en aorta descendente. Leve dilatación de arterias bronquiales. Pequeña hernia hiatal por deslizamiento. No se observa adenopatías. No se observa derrame pleural. Vía aérea principal permeable, con algunas secreciones en tráquea y bronquio fuente izquierdo. Engrosamiento difuso de las paredes bronquiales e impactaciones mucosas periféricas. No se observa focos de condensación. Bandas atelectásicas bibasales de predominio izquierdo. Tenue patrón de atenuación en mosaico pulmonar bilateral. No se identifica lesiones óseas destructivas.

IMPRESIÓN DIAGNÓSTICA:
Sin evidencia de tromboembolismo pulmonar. Leve dilatación de aurícula izquierda. Signos de enfermedad de la vía aérea pequeña. Ateromatosis aórtica. Hernia hiatal.